TC de tórax
Hallazgos: Examen técnicamente adecuado, con buena opacificación de la arteria pulmonar y sus ramas segmentarias. No se observan defectos de llene en el árbol arterial pulmonar evaluable compatibles con trombos. Tronco de la arteria pulmonar de 27 mm de diámetro, sin cambios. Cámaras cardiacas de tamaño conservado, con relación VD/VI < 1. Grandes vasos mediastínicos sin alteraciones. Derrame pleural de leve cuantía a izquierda. Persisten las adenopatías retro traqueales y subcarinales. Árbol traqueo-bronquial principal permeable. Tubo traqueal a 38 mm de la carina. Aumento del extenso compromiso parenquimatoso bilateral, apreciándose disminución del vidrio esmerilado de distribución periférica y peribroncovascular en las regiones descritas previamente, el cual ha sido parcialmente reemplazado por focos de condensaciones, las cuales se asocian actualmente a dilataciones bronquiales incluyendo bronquiolectasias por tracción y engrosamiento del intersticio de predominio periférico. Focos de condensación de ambos lóbulos inferiores mayor a derecha. Tubo de traqueostomía in situ. Esqueleto torácico sin lesiones de aspecto agresivo. Catéter venoso central bilateral con extremo distal en vena cava superior. Sonda enteral con extremo distal en cámara gástrica.
Impresión diagnóstica: Examen sin evidencias de tromboembolismo pulmonar. Persisten los hallazgos altamente sugerentes de neumonía COVID 19, con signos de organización y algunos elementos de aspecto fibrótico. Derrame pleural de leve cuantía a izquierda. Adenopatías mediastínicas.